TC de tórax

Hallazgos:
Presencia de artefacto de movimiento respiratorio que deteriora la calidad de la imagen. Tráquea y bronquios principales permeables. Extenso compromiso difuso de ambos campos pulmonares con gradiente ápico- basal, caracterizado por retículo, panalización bronquiectasias y bronquiolectasias por tracción, que asocia imágenes de vidrio esmerilado. No son visibles imágenes sugerentes de condensación ni nódulos de aspecto sospechoso. Tronco de la arteria pulmonar mide 35 mm. Resto de los vasos mediastínicos exhiben trayecto y calibre normal. Placas ateromatosas calcificadas aorticas. Superficies pleurales sin alteraciones. No se observa derrame pleural. No se observa linfonodos mediastínicos aumentados de tamaño. Corazón de tamaño conservado. Esqueleto torácico sin lesiones infiltrativas ni traumáticas.

Impresión diagnóstica:
Enfermedad pulmonar intersticial fibrosante extensa, con patrón consistente con UIP. Dilatación del tronco de la arteria pulmonar. Ateromatosis aortica y coronaria.